TC DE TÓRAX
ANTECEDENTES: Trasplante hepático. Tos crónica. Masa cervical. Se cuenta exámenes previos, el más reciente una tomografía del 28 de diciembre de 2019 para comparar.
DESCRIPCIÓN DE HALLAZGOS: Vía aérea principal permeable. Algunas secreciones traqueobronquiales. No se observan focos de condensación ni nódulos sospechosos mayores de 3 mm. Superficies pleurales y pericardio sin alteraciones. Corazón de tamaño normal. Calcificaciones en arterias coronarias. Grandes vasos mediastínicos de trayecto y calibre normal. Placas de ateroma calcificadas del arco aórtico y aorta descendente. No se observan adenopatías mediastínicas. Pequeños linfonodos epipericárdicos menores de 5 mm, inespecíficos y sin cambios. Esqueleto torácico sin lesiones traumáticas ni destructivas. Cambios degenerativos de la columna dorsal que no han variado. En segmentos visibles del abdomen se identifican lesiones hepáticas y renales derechas de aspecto quístico. Lesión en cabeza pancreática de 14 mm ya conocida, que se corresponde a lesión quística descrita en RM de mayo de 2019.
IMPRESIÓN: Ateromatosis aortocoronaria. Quistes hepáticos y renales de aspecto simple. Lesión quística en cabeza pancreática ya conocida.